Informe de TC de tórax

Antecedentes:
CA de colon derecho operado. Control.

Hallazgos:
Tráquea y bronquios permeables. Parénquima pulmonar sin focos de condensación ni nódulos sospechosos. Superficies pleurales normales, sin derrame. Corazón y grandes vasos sin cambios. Leve cantidad de líquido pericárdico. No se observan linfonodos hiliares o mediastínicos aumentados de tamaño. No se identifican lesiones óseas. Pequeño nódulo cutáneo anterior izquierdo también sin variaciones.

Impresión:
Examen sin hallazgos sugerentes diseminación de su enfermedad en el tórax.